Informe de TC de tórax

Hallazgos:
Árbol traqueo bronquial principal permeable. Pulmones sin focos de condensación. No se observa nódulos de aspecto sospechoso. No se observa derrame pleural. Superficies pleurales y pericardio sin lesiones. Corazón de tamaño normal. Grandes vasos mediastínicos son de trayecto y calibre normal. Linfonodos mediastínicos de tamaño normal. No se observa lesiones infiltrativas en esqueleto torácico. Signos de by-pass gástrico resectivo con esófago - entero anastomosis, con pequeña hernia hiatal de la anastomosis.

Impresión:
Examen sin hallazgos de diseminación torácica.